INFORME DE TC DE TÓRAX

DESCRIPCIÓN DE HALLAZGOS:
Traquea y bronquios permeables, de calibre normal. Nódulos pulmonares sin cambios al comparar con estudio de enero. No han aparecido otros nódulos. No se observan focos de condensación. Banda atelectásica en la língula y lóbulo inferior derecho. No se observa derrame pleural. Grandes vasos mediastínicos y corazón sin cambios. No se observa adenopatías hiliares mediastínicas. Tiroides disminuida de volumen con un nódulo calcificado a izquierda.

IMPRESIÓN:
Nódulos pulmonares sin cambios al comparar con estudios previos.